TOMOGRAFÍA COMPUTADA DE TÓRAX
HALLAZGOS: Grandes vasos mediastínicos de trayecto y calibre conservado. No se observan signos de hematoma ni disección aórtica. Corazón de tamaño normal. Discreta cantidad de líquido pericárdico. Linfonodos hiliares y mediastínicos de tamaño normal. Tráquea y bronquios permeables, de calibre conservado. Enfisema pulmonar centrolobulillar y paraseptal mayor en los lóbulos superiores. Opacidad en vidrio esmerilado inespecífico, en ambos campos pulmonares. En el lóbulo inferior derecho se observa una opacidad nódular de 17 mm de diámetro, con atenuación en vidrio esmerilado asociado a un área más densa central de 6 mm. No se observa derrame pleural. Nódulo tiroideo izquierdo de 12 mm.
IMPRESIÓN: Examen sin evidencias de síndrome aórtico agudo. Enfisema pulmonar. Opacidad nodular mixta en el lóbulo inferior derecho que se sugiere controlar en tres meses.